Tomografía computada de tórax

Descripción de hallazgos:
Árbol tráqueo-bronquial principal permeable. Grandes vasos mediastínicos de trayecto y calibre normal. Pulmones adecuadamente insuflados. Se observa leve a moderado neumotorax derecho, asociado a enfisema buloso apical bilateral, con bulas de hasta 30 mm a derecha y 25 mm a izquierda. No se observa desviación del mediastino. Leve enfisema centrolobulillar y paraseptal. Impactacion mucosa en bronquio segmentario basal posterior izquierdo. Broncocele basal posterior izquierdo rodeado de hipodensidad del parenquima. Se observa enfisema subcutáneo extenso bilateral que alcanza ambos brazos y región cervical. Tubo pleural ingresa por cuarto espacio intercostal derecho dirigiendose hacia cefálico por el espacio pleural. Atelectasia segmento superior lóbulo inferior derecho. Opacidad lineal retractil, con aspecto de sutura, adyacente al segmento superior del LII, asociado a bronquiectasias por tracción. No se observa derrame pleural. No se observa linfonodos mediastínicos aumentados de tamaño. Corazón de tamaño normal.

Impresión:
Neumotorax derecho leve a moderado. Enfisema subcutaneo. Enfisema buloso apical. Broncocele LII. Atelectasia lóbulo inferior derecho.